Informe de TC de tórax
Hallazgos: Árbol traqueo-bronquial principal permeable. Engrosamiento bronquial con bronquiectasias cilíndricas para ambos lóbulos inferiores. No se observan focos de condensación. Nódulo en vidrio esmerilado de 7 mm (imagen 85) en el segmento apical del LSD. También se identifica un nódulo sólido en el segmento superior del LII de 4 mm (imagen 131) y otro nódulo de similares características de 2 mm (imagen 47) en el LSI. Opacidades reticulares irregulares periféricas, de predominio basales más acentuadas a derecha. Se asocian a bronquiectasias por tracción. Superficies pleurales y pericardio sin alteraciones. Corazón de tamaño normal. Calcificación de la válvula aórtica. Extensas calcificaciones parietales de las arterias coronarias. Grandes vasos mediastínicos de trayecto y calibre normales. Ateromatosis parietal calcificada de la aorta, arco aórtico y del origen de la arteria subclavia izquierda. No se observan linfonodos mediastínicos mayores a 10 mm. Extensa osificación del ligamento longitudinal anterior.. Esqueleto torácico sin lesiones traumáticas ni de aspecto agresivo. Múltiples granulomas calcificados hepáticos de hasta 4 mm de diámetro mayor. Nefrolitiasis izquierda no obstructiva de 3 mm.
Impresión: Enfermedad pulmonar intersticial con patrón de probable UIP. Bronquiectasias en ambos lóbulos inferiores. Nódulos pulmonares bilaterales, de carácter indeterminado. Ateromatosis cálcica aortocoronaria. Esclerosis cálcica de la válvula aórtica. Extensa osificación del ligamento longitudinal anterior, considerar posible DISH. Nefrolitiasis izquierda no obstructiva.